Hallazgos: Calcificaciones valvulares aórtica, con es con de calcio de 859. Válvula aórtica tricúspide. Apertura limitada en sístole, con área valvular por planimetria de 1,31 cm². Origen de las coronaria normales. Calcificaciones en arterias coronarias. Anillo valvular aórtico de 29 x 28 mm. Plano valvular de 33 x 37 x 38 mm. Seno de Valsalva de 41 mm. Unión sino tubular de 30 mm. Aorta torácica ascendente de de 36 mm. El cayado aórtico de 26 mm. Aorta torácica descendente elongada de 26 mm. Placa de ateroma calcificadas en aorta ascendente distal, cayado y aorta descendente. No se identifican hematomas murales ni flap de disección. Origen común de arteria carotídea izquierda y tronco braquiocefálico. Calcificación en origen de troncos vasculares supraaórticos, que no determinan áreas de estenosis significativas. Corazón con crecimiento de cavidades izquierdas. VI de 47 mm. Hipoquinesia global del VI. Pared septal mide 11 mm y paredes postero lateral mide 11 mm. Adelgazamiento miocárdico en ápex. FEVI aproximada de 48%. Tráquea y bronquios aumentados de calibre. Enfisema pulmonar de moderada cuantía, distribución centrolobulillar y paraseptal , predominio en lóbulos superiores. No se identifican áreas de condensación. Bandas fibro retractiles parcialmente calcificada en lóbulo superior derecho. Discreto engrosamiento intersticial periférico con alguna líneas septales. Bandas atelectásicas bibasales con escasas pequeñas bronquiectasias por tracción. Derrame pleural bilateral de leve cuantía, con espesores de 10 mm. Arteria pulmonar de 35 mm, con una relación aorto-pulmonar de 1:1. Múltiples linfonodos en mediastino. Glándula tiroides con nódulo calcificado en el espesor tiroideo izquierdo de 10 mm. Pared del tórax continua. No se identifican lesiones óseas destructivas. Cambio degenerativo de la columna dorsal. Como hallazgo incidental se ha observada morfología sugerente de estenosis pieloureteral renal izquierda. Aspecto de quiste hepático. Se observa contacto directo de la tabla interna baja del esternón con la pared libre del VD, aunque presenta movimiento independiente en la recontrucción cine, lo que indica que no hay adherencias.
Impresión diagnóstica: Esclerosis cálcica de válvula aórtica tricúspide. Score de calcio valvular aórtico de 859. Raíz aórtica con dilatación leve, aorta ascendente de calibre normal. Ateromatosis aortocoronaria. función sistólica leve del VI, asociado a moderada dilatación. Signos de congestión pulmonar. Moderado enfisema pulmonar. Leve derrame pleural bilateral. Nódulo tiroideo izquierdo.